Informe de TC de tórax
Hallazgos: Examen técnicamente adecuado, con buena opacificación de la arteria pulmonar y sus ramas. No se observan defectos de llene en el árbol arterial pulmonar compatibles con trombos. Tronco de la arteria pulmonar de 24 mm de diámetro. Cámaras cardíacas de tamaño conservado, con relación VD/VI < 1. Grandes vasos mediastínicos sin alteraciones. No se observan linfonodos mediastínicos aumentados de tamaño. Superficies pleurales y pericardio sin alteraciones. Árbol traqueo-bronquial principal permeable. Pulmones sin imágenes de condensación. No se observan nódulos mayores de 3 mm. Opacidades apicales de aspecto residual. Bandas atelectásicas subsegmentarias bibasales. Esqueleto torácico sin lesiones. Incidentalmente se observan imágenes redondeadas hipodensas en hígado de hasta 16 mm y en riñón izquierdo.
Impresión diagnóstica: Examen sin evidencias de tromboembolismo pulmonar.